TOMOGRAFÍA COMPUTADA DE TÓRAX

HALLAZGOS:
Árbol tráqueo-bronquial principal permeable. No se identifica imágenes de condensación. Pequeños nódulos en vidrio esmerilado de 5 mm en el segmento anterior del lóbulo superior derecho (imagen 82) y de 4 mm en el segmento lateral del lóbulo medio (imagen 141), sin cambios. Nódulo lingular de 3 mm, también sin cambios. Mínimo enfisema pulmonar centrolobulillar. Superficies pleurales y pericardio sin alteraciones. Corazón de tamaño normal. Ya no es evidente la imagen nodular en mediastino anterior. Grandes vasos mediastínicos de calibre y trayecto conservados, permeables. Leve ateromatosis cálcica aórtica. Como variante anatómica se identifica origen de la arteria vertebral izquierda desde el cayado aórtico. No se observan linfonodos mediastínicos aumentados de tamaño. No se identifica lesiones óseas traumáticas ni destructivas. Pequeñas calcificaciones mamarias bilaterales. Tiroides con un tenue nódulo hipodenso a derecha.

IMPRESIÓN:
Mínimo enfisema pulmonar. Ateromatosis aórtica.